INFORME DE TC DE TÓRAX
HALLAZGOS: Examen técnicamente adecuado, con buena opacificación de la arteria pulmonar y sus ramas. Se identifica reflujo de medio de contraste en las venas suprahepáticas, que puede estar en contexto de insuficiencia cardiaca derecha. Correlacionar con antecedentes clínicos. No se observan defectos de llene en el árbol arterial pulmonar compatibles con trombos. Aumento de calibre del tronco de la arteria pulmonar, mide hasta 35 mm de diámetro. Resto de los grandes vasos mediastínicos sin alteraciones. Ateromatosis aórtica. Cámaras cardiacas aumentadas de tamaño, con relación VD/VI < 1. Pericardio sin alteraciones. Árbol traqueo-bronquial principal permeable. Leve enfisema pulmonar centroacinar. Opacidades parenquimatosas en vidrio esmerilado múltiples en ambos lóbulos superiores, del lóbulo medio y en el segmento superior del lóbulo inferior izquierdo,peribroncovasculares, algunas de base pleural. Atelectasia segmentaria del lóbulo inferior derecho. Nódulo sólido de 7 mm del segmento basal lateral del lóbulo inferior derecho. Derrame pleural bilateral hipodenso, de moderada cuantía, mayor a derecha. Linfonodos mediastínicos aumentados de tamaño hasta 11 mm a nivel pretraqueal y subaórtico. Esqueleto torácico sin lesiones traumáticas ni infiltrativas evidentes. Espondilosis dorsal. Imágenes ovaladas, hipodensas en el riñón izquierdo, de hasta 11 mm, no caracterizables en este estudio.
IMPRESIÓN: Examen sin evidencias de tromboembolismo pulmonar. Aumento de calibre del tronco de la arteria pulmonar. Enfisema pulmonar. Opacidades parenquimatosas peribroncovasculares bilaterales. Considerar origen inflamatorio - infeccioso dentro de los posibles diagnósticos diferenciales. Correlacionar con antecedentes clínicos. Nódulo sólido del lóbulo inferior derecho. Se sugiere controlar. Atelectasia segmentaria del lobulo inferior derecho. Derrame pleural bilateral, mayor a derecha Adenopatías mediastínicas, inespecíficas.